Informe de TC de tórax
Hallazgos: Árbol tráqueo-bronquial principal permeable. Grandes vasos mediastínicos de trayecto y calibre normal. Aorta ascendente de 31mm de diámetro, descendente de 25mm y tronco arteria pulmonar de 22mm. Pulmones bien insuflados, mínimo enfisema. Sin imágenes de condensación, nódulo de 3 mm en segmento posterior del LID. No se observa derrame pleural. No se observa linfonodos mediastínicos aumentados de tamaño. Corazón de tamaño normal. Signos desgenerativos articulación esternoclavicular. Espondilosis dorsal. Fractura antigua arco anterior 8ª costilla derecha.
Impresión: Signos degenerativos óseos. Nódulo pulmonar indeterminado, eventualmente controlar en un año con TC. Mínimo enfisema.